Hallazgos: Arteria pulmonar y aorta permeables, de calibre normal. Corazón de tamaño normal. No se observan adenopatías mediastínicas. Tráquea y bronquios principales permeables. Pulmones bien insuflados. No se observan focos de condensación ni masas pulmonares. No se observa derrame pleural, neumotórax ni neumomediastino. En ventana ósea se observa rasgo de fractura del arco posterior de la undécima costilla izquierda, sin desplazamiento significativo de fragmentos.
Impresión diagnóstica: Fractura de arco posterior de undécima costilla izquierda.